INFORME DE TC DE TÓRAX

DESCRIPCIÓN DE HALLAZGOS:
Tráquea y bronquios principales permeables. Bandas atelectásicas en base pulmonar derecha. Leve enfisema centrolobulillar bilateral. No se observa imágenes de condensación. Persiste nódulo subsólido de 5 mm en el segmento apical posterior del lóbulo superior izquierdo (imagen 71), sin cambios significativos. También persiste el nódulo calcificado de 2 mm del lóbulo superior derecho (imagen 99), benigno, sin cambios significativos. No se identifica nuevas imágenes nodulares. Superficies pleurales y pericardio sin alteraciones. Corazón de tamaño normal. Grandes vasos mediastínicos de calibre y trayecto normales. Linfonodos mediastínicos e hiliares de tamaño normal. Esqueleto visible sin lesiones óseas traumáticas ni destructivas. Catéter de reservorio en región pectoral derecha, con catéter con su extremo distal en la aurícula derecha.

IMPRESIÓN:
Pequeño nódulo subsólido del lóbulo superior izquierdo, sin cambios significativos. Enfisema pulmonar.